TC de tórax

Hallazgos:
Árbol traqueo bronquial permeable. Pulmones hipoinsuflados sin imágenes de condensación ni nódulos sospechosos. Enfisema centrolobulillar moderado. Superficie pleural sin alteraciones. Grandes vasos mediastínicos de trayecto y calibre conservado. Origen común tronco braquiocefálico derecho y carótida común izquierda. Placas de ateromatosis calcificada en la aorta descendente. Corazón de tamaño conservado. No se observan linfonodos mediastínicos aumentados de tamaño. Hernia hiatal por deslizamiento con ascenso parcial del fondo gástrico. Dilatación del esófago, con contenido líquido en su lumen. Nódulos tiroideos bilaterales. Calcificación de 8 mm en mama derecha. Hemangioma de cuerpo vertebral dorsal D7-D8. Espondilosis dorsal. Fractura por aplastamiento de cuerpo vertebral de L1.

Impresión:
Sin evidencia de compromiso neoplásico torácico. Enfisema centrolobulillar moderado. Nódulos tiroideos. Hernia hiatal. Ateromatosis aórtica.